TOMOGRAFÍA COMPUTADA DE TÓRAX

DESCRIPCIÓN DE HALLAZGOS:
Catéter con reservorio que ingresa por vena subclavia izquierda con extremo distal a nivel de aurícula derecha. Mastectomía derecha. Árbol traqueo bronquial permeable. Grandes vasos mediastínicos y principales ramas de calibre y trayecto conservado. No se observa linfonodos aumentados de tamaño a nivel mediastínico ni hiliar. No se observa derrame pleural ni neumotórax. Han aparecido tres nódulos pulmones en el lobulo inferior izquierdo, uno de 2 mm a nivel del segmento basal posterior , uno de 6 mm subpleural a nivel del segmento basal posterior y uno de 5 mm en el segmento basal anteromedial, yuxtadiafragmatico. Nódulo pulmonar de 3 mm localizado en segmento posterior de lóbulo superior derecho y otro en el segmento apico posterior del lobulo superior. Se revisa tomografía previa y ambos ya estaban presentes. No presentan cambios significativos. Lesión mixta (lítica-blastica) que compromete aproximadamente un tercio del cuerpo vertebral de T10, adyacente a la base del pedículo derecho, de aproximadamente 13 mm de diámetro mayor. Material de fijación a nivel de columna dorsal baja.

IMPRESIÓN DIAGNÓSTICA:
Lesión mixta a nivel de T10 y nódulos pulmonares de reciente aparición, que probablemente correspondan a implantes secundarios.